Informe de TC de tórax

Hallazgos:
Árbol tráqueo-bronquial principal permeable. Pulmones adecuadamente insuflados, sin imágenes de condensación ni nódulos sospechosos. Trazas de enfisema centrolobulillar. Superficies pleurales y pericardio sin alteraciones. No se observa derrame pleural. Grandes vasos mediastínicos de trayecto y calibre normal. Corazón de tamaño normal. No se observa linfonodos mediastínicos aumentados de tamaño. No se identifica lesiones óseas traumáticas ni destructivas. Cambios degenerativos en columna dorsal. Pequeña hernia hiatal. Resto sin cambios.

Impresión diagnóstica:
Examen sin evidencia de diseminación torácica de primario conocido.